Descripción de hallazgos: Tráquea y bronquios principales permeables. No se visualiza condensaciones. Tenues densidades nodulares centrolobulillares en los lóbulos superiores menores de 2 mm, posiblemente en relación con hábito tabáquico. Atelectasia subsegmentarias en segmento medial del lóbulo medio y língula. En el segmento anterior del lóbulo superior derecho se observa un nódulo de 3 mm (imagen 68). Superficies pleurales lisas. Corazón de tamaño normal. Pericardio sin alteraciones. Grandes vasos mediastínicos de calibre conservado. El tronco de la arteria pulmonar mide 28 mm. Placas de ateroma calcificadas en aorta torácica y arterias coronarias. No se aprecia linfonodos mediastínicos aumentados de tamaño. Linfonodo hiliar izquierdo calcificado. No se identifica lesiones óseas destructivas. HALLAZGOS: Atelectasias subsegmentarias en lóbulo medio y língula. Pequeño nódulo pulmonar derecho, de aspecto inespecífico. Ateroesclerosis aortocoronaria.